Informe de TC de tórax
Hallazgos: Árbol tráqueo bronquial principal permeable. Bronquiectasias cilíndricas bilaterales de predominio basal. Enfisema centrolobulillar y paraseptal bilateral leve a moderado. Nódulo sólido de 4 mm de bordes bien definidos en el segmento lingular (Imagen 180), sin cambios con respecto a examen previo. Persisten algunas pequeñas opacidades nodulares peribronquiolares en el lóbulo superior derecho, la mayor de 7 mm, sin cambios. No se observa focos de condensación. Superficies pleurales sin alteraciones. No se observa derrame pleural. Corazón de tamaño normal. Calcificaciones en arterias coronarias. Pericardio fino. Grandes vasos mediastínicos de trayecto y calibre conservados. Ateromatosis aórtica. Linfonodos mediastínicos no mayores a 10 mm. El tejido con densidad de partes blandas peribroncovascular hiliar derecho que se extendía al mediastino no es bien caracterizable en este estudio no contrastado, sin embargo, no impresiona haber crecido. Acuñamiento anterior del cuerpo vertebral L1 sin cambios. Nódulo tiroideo izquierdo y nódulo de estirpe lipomatosa en los músculos de la región escapular derecha, sin cambios.
Impresión: Examen sin cambios respecto de tomografía de enero de 2017.